HALLAZGOS:
Aorta torácica y todos sus segmentos permeables, de calibre habitual, sin imágenes endoluminales sugerentes de flap de disección, úlceras penetrantes o imágenes espontáneamente hiperdensas en fases no contrastadas, que sugieran hematoma intramural. Algunas placas calcificadas ateromatosas en el arco aórtico. Ateromatosis hipodensa en el origen de la subclavia izquierda, que determina estenosis menor a un 50%. El tronco de la arteria pulmonar mide 26 mm. Restantes grandes vasos mediastínicos de trayecto y calibre habitual. Corazón con crecimiento auricular izquierdo. No se observa derrame pericárdico. Calcificaciones coronarias. No se observan linfonodos mediastínicos mayores a 10 mm. Ascenso del fondo y parte del cuerpo gástrico a nivel supradiafragmático, con presencia de contenido líquido intraluminal gástrico y esofágico, con leve dilatación de este último. Árbol traqueobronquial principal permeable con escasas secreciones traqueales. Enfisema pulmonar paraseptal y centroacinar moderado bilateral. No se observan focos de condensación. Tenues opacidades en vidrio esmerilado periféricas bibasales. No se observa derrame pleural. Estructura ósea sin lesiones de aspecto pasivo Cambios degenerativos cervicales bajos.

IMPRESIÓN DIAGNÓSTICA:
Estudio de aorta sin hallazgos significativos. Hernia hiatal, con ascenso del fondo y parte del cuerpo gástrico, asociado a retención líquida intraluminal y leve dilatación esofágica. Enfisema pulmonar. Tenues opacidades en vidrio esmerilado bibasales, que pudiese tener un origen inflamatorio - Infeccioso. Dilatación aurícular izquierda. Ateromatosis aortocoronaria y placa ateromatosa hipodensa subclavia izquierda, con estenosis menor un 50%.